DESCRIPCIÓN DE HALLAZGOS:
Árbol traqueo-bronquial principal permeable. Traqueocele posterolateral derecho, no complicado. Múltiples focos de opacidad en vidrio esmerilado, bilaterales, con compromiso de todos los lóbulos pulmonares, predominantemente periféricos y peribroncovasculares, asociado a focos de condensación y bandas pleuroparenquimatosas mayor en ambas bases. Dilatación bronquial lingular y segmento medial del lóbulo medio. No se observa derrame pleural ni pericárdico. Corazón de tamaño normal. Grandes vasos mediastínicos de calibre conservado. No se observan linfonodos mediastínicos mayores de 10 mm. El esqueleto torácico sin lesiones destructivas. Lesión esclerótica en quinto arco costal derecho, de aspecto no agresiva.

IMPRESIÓN DIAGNÓSTICA:
Neumopatía multifocal, con hallazgos altamente sospechosos de neumonía por Covid-19. Lesión esclerótica en quinto arco costal derecho, de aspecto no agresiva.